Informe de TC de tórax

Hallazgos:
No se observan defectos de llene endoluminales en la circulación arterial pulmonar sugerentes de trombos. El tronco de la arteria pulmonar mide 27 mm. No se identifica aumento de tamaño de las cámaras cardiacas, con un índice VD/VI < 1. Aorta torácica permeable y de calibre normal, sin imágenes parietales hiperdensas ni flap de disección. Pequeñas placas ateromatosas mixtas parietales de aorta y tronco supraaórticos. Árbol traqueo-bronquial principal permeable, con secreciones en la tráquea. Pulmones sin focos de condensación. Nódulo pulmonar sólido de 4 mm a nivel del segmento inferior de la língula. Superficies pleurales y pericardio sin alteraciones. Corazón de tamaño normal. No se identifican linfonodos mediastínicos aumentados de tamaño ni lesiones óseas de aspecto agresivo. Aumento de tamaño difuso de la glándula tiroides. Tejido tímico en mediastino anterior, inespecífico.

Impresión:
Nódulo pulmonar izquierdo de naturaleza indeterminada. Ateromatosis de aorta y troncos supraaórticos. Bocio difuso.